Descripción de hallazgos: Árbol traqueo-bronquial principal permeable. Pulmones adecuadamente insuflados. Se identifican múltiples nódulos bilaterales, el mayor en el lóbulo inferior izquierdo, de 26 mm. Focos de opacidad en vidrio esmerilado en ambos lóbulos superiores, de aspecto inespecífico. Superficies pleurales y pericardio sin alteraciones. Corazón de tamaño normal. Grandes vasos mediastínicos de trayecto y calibre normales. Adenopatias hiliares y paratraqueales bilaterales. Esqueleto torácico sin lesiones evidentes.
Impresión: Múltiples nódulos pulmonares bilaterales compatibles con metástasis de melanoma conocido.